Tomografía computada de tórax

Descripción de hallazgos:
Respecto a estudio anterior, se mantiene el componente de partes blandas ocupando el hilio derecho, con aparente extensión al lóbulo inferior, el que persiste atelectásico. Amputa la rama arterial para ese lóbulo y estenosa el bronquio interlobar. Se mantiene el engrosamiento septal y peribronquial del lóbulo medio y superior derecho, probablemente secundario a ectasia linfática. El derrame pleural ha aumentado y se asocia a áreas de engrosamiento irregular de la pleura parietal y a la presencia de nódulos pleurales parietales. Persisten las adenopatías paratraqueales derechas, paratraqueales izquierdas, subcarinales, hiliares derechas, yuxtafrénicas derecha, paracardiacas y retroperitoneales, de similar tamaño que en examen previo. Se observa la aparición de un área de vidrio esmerilado a nivel del segmento superior del lóbulo inferior izquierdo. Moderado enfisema paraseptal bilateral. Corazón de tamaño normal. Pequeño foco esclerótico en el cuerpo vertebral de L1 que mide aproximadamente 8 mm, que pudiese corresponder a un foco de enostosis.

Impresión diagnóstica:
Hallazgos sugerentes de neoplasia central derecha, con compromiso pleural ipsilateral. Se asocia a adenopatías mediastínicas, hiliares derechas, parietales y retroperitoneales. Derrame pleural derecho, de mayor cuantía que en examen previo. Área de vidrio esmerilado en el lóbulo inferior izquierdo, inespecífica. Moderado enfisema pulmonar.